Informe de TC de tórax

Hallazgos:
Tronco de la arteria pulmonar y sus ramas principales se observan adecuadamente opacificados, sin imágenes sugerentes de trombos endoluminales. Su calibre se encuentra dentro de límites normales. Relación ventrículo derecho, ventrículo izquierdo menor a 1. Corazón de tamaño normal. Vía venosa central ingresando por vena subclavia derecha con extremo distal a nivel de aurícula derecha. Placa de ateromas calcificadas a nivel del cayado aórtico. Vasos supraaórticos de configuración habitual. No observo linfonodos mediastínicos mayores a 10 mm. Árbol traqueo bronquial de calibre conservado, permeable. Campo pulmonar adecuadamente expandido se observa un área de vidrio esmerilado en el segmento apical del lóbulo superior derecho, de aspecto inespecífico, no identificándose imágenes sugerentes de nódulos. Atelectasia bibasales asociado a moderada cantidad de derrame pleural bilateral. No observo signos de neumotórax. Múltiples imágenes compatibles con implantes secundario a nivel vertebral.

Impresión:
Examen negativo para TEP. Derrame pleural bilateral asociado a atelectasia bibasales. Enfermedad metastásica ósea múltiple en los segmentos visibles.